Hallazgos: Traquea y bronquios principales permeables y de calibre normal. En ambos pulmones se observan varios nódulos, algunos de morfología irregular, espiculada, el mayor de ellos de 9 mm ubicado en el segmento anterior del lóbulo inferior derecho. También se observan algunos nódulos pleurales, visibles en el hemitórax derecho. En el pulmón izquierdo se observa condensación de gran parte del lóbulo inferior izquierdo. Moderado derrame pleural izquierdo, loculado y con engrosamiento de la pleura, que es visible en este examen sin uso de contraste endovenoso. Grandes vasos de configuración y calibre normal. Ateromatosis aórtica y de arterias coronarias. Cirugía revascularización miocárdica. Corazón de tamaño normal. No se observan linfonodos hiliares o mediastínicos aumentados de tamaño. Glándulas suprarrenales normales. Lesiones focales hepáticas y ascitis. En la estructura ósea se observan múltiples lesiones líticas distribuidas difusamente con aspecto de lesiones secundarias.
Impresión diagnóstica: Moderado derrame pleural izquierdo loculado, posiblemente neoplásico. Condensación del lóbulo inferior izquierdo. Nódulos pulmonares bilaterales de aspecto metastásico y nódulos pleurales derechos. Compromiso óseo de aspecto metastásico.